TC de tórax

Hallazgos:
Árbol tráqueo-bronquial principal permeable. No se observan imágenes de condensación ni nódulos sospechosos. Atelectasias de los segmentos basales del lóbulo inferior izquierdo y segmento inferior lingular, que determinan ascenso del diafragma ipsilateral. Atelectasias subsegmentarias del lóbulo medio e inferior derecho. Superficies pleurales y pericardio sin alteraciones. Mínimo derrame pleural izquierdo. Cámaras cardíacas de tamaño conservado, con relación VD/VI <1. Grandes vasos mediastínicos de trayecto y calibre normal. Trombo flotante en el arco aórtico, distal al origen de los vasos supraaórticos, de aproximadamente 26 mm de largo por 18 mm de base. Defecto de llene central en el origen de las ramas segmentarias de la arteria lobar superior derecha. No se observa linfonodos mediastínicos ni hiliares aumentados de tamaño. No se observan lesiones óseas traumáticas ni destructivas en el esqueleto torácico.

Impresión:
Tromboembolismo pulmonar agudo en origen de las ramas segmentarias de la arteria lobar superior derecha, sin signos de sobrecarga del ventricular derecho. Trombo flotante del arco aórtico. Atelectasias de los segmentos basales del lóbulo inferior izquierdo, segmento inferior lingular y subsegmentarias derechas. Mínimo derrame pleural izquierdo.